Tomografía computada de tórax
Hallazgos: Vía aérea principal permeable. Atelectasia de gran parte de los lóbulos inferiores y de la región posterior de los lóbulos superiores. Pequeña imagen quística pulmonar aislada en el lóbulo superior derecho. Derrame pleural laminar bilateral. Grandes vasos mediastínicos permeables y de calibre conservado. Corazón de tamaño normal. No se observa derrame pericárdico. Placas de ateroma parcialmente calcificadas aórticas. Linfonodos mediastínicos de tamaño normal. Pequeña hernia hiatal por deslizamiento y sobredistensión del esófago torácico por líquido. Esqueleto torácico sin lesiones destructivas. Incurvación escoliótica de columna dorsal de convexidad derecha. Nódulo sólido de 14 mm en la región mamaria derecha, bien delimitado, inespecífico.
Impresión: Atelectasia de los lóbulos inferiores. Derrame pleural laminar bilateral. Ateromatosis aórtica. Pequeña hernia hiatal. Nódulo mamario derecho.